Informe de TC de tórax

Descripción de hallazgos:
Árbol traqueo-bronquial principal permeable. Pulmones adecuadamente insuflados, sin imágenes de condensación. Nódulo calcificado en segmento apico-posterior izquierdo (img 51). Nódulo subsólido de 4 mm lingular (img 80) Superficies pleurales y pericardio sin alteraciones. Corazón de tamaño normal. Grandes vasos mediastínicos de trayecto y calibre normales. No se observan linfonodos mediastínicos mayores de 10 mm en diámetro menor. Esqueleto torácico sin lesiones traumáticas ni infiltrativas evidentes. Tiroides impresiona aumentada de tamaño con nódulos tiroideos a izquierda de hasta 15 mm.

Impresión:
Nódulo subsólido de 4 mm en la língula. Se sugiere control en 3 meses. Nódulos tiroideos.